Descripción de hallazgos:
Aterosclerosis aórtica con algunas placas gruesas de morfología irregular en la aorta descendente. Dilatación de la raíz y la aorta ascendente. La medidas de la aorta son las siguientes: Anillo valvular: 30 mm. Región sinusal 42 mm. Unión sinotubular: 32 mm. Aorta ascendente (región tubular): 45 mm. Cayado aórtico: 35 mm. Descendente: 32 mm. El nacimiento de las arterias coronarias es normal. Corazón aumentado de tamaño a expensas de cavidades izquierdas. Engrosamiento y gruesas calcificaciones en la válvula aórtica. Arteria pulmonar de calibre conservado, mide 26 mm. No se observan focos de condensación ni nódulos sospechosos. No se observa derrame pleural.

Impresión:
Dilatación de aorta ascendente. Valvulopatía aórtica. Cardiomegalia.